TC de tórax
Antecedentes clínicos: Tos en estudio.
Hallazgos: Árbol traqueobronquial principal permeable. Escasas secreciones traqueales y leve engrosamiento bronquial difuso hacia los lóbulos inferiores. No se identifican focos de condensación ni nódulos sospechosos. En estudio espiratorio se observan un patrón de atenuación no homogénea del parénquima pulmonar en lóbulos inferiores con algunas áreas parcheadas y menor atenuación de las bases pulmonares. Estructuras vasculares pulmonares de calibre y distribución habitual. En lóbulos superiores y regiones medias, la atenuación del parénquima muestra un discreto aumento homogéneo de su densidad y gradiente anteroposterior esperables con la espiración. Superficies pleurales y pericardio sin alteraciones. Corazón de tamaño normal. Grandes vasos mediastínicos de trayecto y calibre normales. Linfonodos mediastínicos de tamaño normal. Esqueleto torácico sin lesiones traumáticas ni infiltrativas evidentes.
Impresión: Discreto engrosamiento bronquial con algunas áreas de atrapamiento aéreo en lóbulos inferiores. Resto sin hallazgos patológicos significativos.